HALLAZGOS: Árbol traqueo-bronquial principal permeable.Leve engrosamiento de la sparedes bronquiales. Múltiples nódulos pulmonares, de preodminio centrolobulillares, algunos de ellos marginados por escaso vidrio esmerilado y en relación a la vía aérea pequeña distal, y otros parcialmente confluentes con morfología en árbol en brote. Los de mayor tamaño se ubican en segmento anterior del LSD de 8 mm (imagen 146 SE1) y segemnto basal posteiror derecho de 11 mm (imagen188 SE1). No se observan imágenes de condensación. Leve engrosamiento septal, de predominio peribroncovascular y a derecha. Superficies pleurales y pericardio sin alteraciones. Corazón de tamaño normal. Grandes vasos mediastínicos de trayecto y calibre normales. Adenopatías mediastínicas, hiliares y axilares bilaterales. Las de mayor tamaño en situación paratraqueal e hiliar derechas, de hasta 17 mm. Esqueleto torácico sin lesiones traumáticas ni infiltrativas evidentes.
IMPRESIÓN: Múltiples nódulos pulmonares bilaterales, de predominio centrolobulillares, asociado a leve engrosamiento septal y de las paredes bronquiales. Considerar etiología inflamatoria-infecciosa, parece menos posible que corresponda a compromiso secundario. Adenopatías mediastínicas, hiliares y axilares bilaterales.